Informe de TC de tórax
Descripción de hallazgos: Tráquea y bronquios principales permeables. Valoración del parénquima pulmonar limitada por artefacto de movimiento respiratorio, y atelectasias. En estas condiciones no se reconoce nódulos ni masas pulmonares, hay un leve incremento de la atenuación del parénquima pulmonar en vidrio esmerilado que puede ser atribuido a hipoventilación. Atelectasia pasiva de ambos lóbulos inferiores, a derecha con algunas imágenes de impactación mucosa bronquial. No se reconoce adenopatías mediastínicas, como variante anatómica hay vena cava superior izquierda persistente que drena al seno coronario. Aorta torácica aumentada de calibre en la porción ascendente, alcanzando 4 cm., presenta ateromatosis con placas calcificadas en el segmento ascendente de arco y en menor medida la aorta descendente. Corazón globalmente aumentado de tamaño, con electrodos en la orejuela y apex del ventrículo derecho. Aumento de tamaño de la aurícula izquierda, orejuela izquierda permeable. Calcificaciones de las arterias coronarias. Derrame pericárdico moderado con realce lineal del pericardio y un espesor de 2 cm. por delante de la aurícula derecha. Moderado derrame pleural bilateral. Se observa un engrosamiento fusiforme para-aórtico inferior izquierdo por detrás de la crura diafragmática de 18 mm. , que no realza con el medio de contraste, y puede corresponder a una dilatación focal del ducto torácico.
Impresión diagnóstica: Sin evidencias de lesión neoplásica primaria torácica. Derrame pleural bilateral, atelectasia pasiva de los lóbulos inferiores. Cardiomegalia. Derrame pericárdico.